Informe de TC de tórax
Hallazgos: Engrosamiento bronquial leve bilateral. Bronquiectasias en el lóbulo medio con impactación mucosa de la vía aérea distal. En el segmento posterior del lóbulo superior derecho y izquierdo se observan opacidades nodulares centrolobulillares con morfología de árbol en brote. Grandes vasos mediastínicos de trayecto y calibre normal. Ateromatosis aórtica. Pulmones bien insuflados. Pequeñas opacidades nodulares en el lóbulo superior derecho sin cambios al comparar con previo. Han desaparecido los nódulos observados en examen previo en el lóbulo inferior izquierdo. No se observa derrame pleural. No se observa linfonodos mediastínicos aumentados de tamaño. Corazón de tamaño normal.
Impresión: Regresión de los nódulos pulmonares visibles en estudio previo de Enero del 2011. Bronquiectasias en el lóbulo medio. Hallazgos de leve bronquiolitis infecciosa en lóbulos superiores.